TC de tórax
Hallazgos: Árbol traqueo bronquial principal permeable, con engrosamiento difuso de la pared bronquial. No se observan imágenes de condensación. Extenso enfisema paraseptal y centrolobulillar, predominantemente en los lóbulos superiores. Bulas subpleurales apicales derechas y en la región posterior del LII de hasta 46 mm Opacidades apicales irregulares bilaterales, con mayor compromiso a derecha, asociado a disminución de volumen, que impresionan de aspecto cicatricial. Se identifican algunos nódulos calcificados y otros sólidos, de estos últimos dos que miden 4 mm, localizados en el lóbulo superior izquierdo (imagen 45) y en el segmento lateral del lóbulo medio (imagen 96). Corazón de tamaño normal. Superficie pleural y pericardio sin alteraciones. No se observa derrame. Grandes vasos mediastínicos de trayecto y calibre normales. Placas calcificadas en aorta, origen de la arteria subclavia derecha y en arterias coronarias. No se observan linfonodos mediastínicos mayores de 10 mm. Esqueleto torácico sin lesiones traumáticas ni infiltrativas evidentes. Contenido hiperdenso vesicular, que puede corresponder a barro biliar.
Impresión: Opacidades pulmonar apicales bilaterales, mayor a derecha, de aspecto cicatricial. Extenso enfisema pulmonar. Pequeños nódulos pulmonares bilaterales de aspecto inespecífico. Ateromatosis aórtica y coronaria.